Hallazgos:
Examen sin fase angiografica para vasos pulmonares, en estas condiciones se visualizan defectos de llene compatibles con trombos en las arterias para los segmentos apical del LSD, basales anterior, posterior y lateral del LID, lingula y basales posterior y lateral del LII. El tronco de la arteria pulmonar mide 26 mm. Cámaras cardíacas aumentadas de tamaño, con relación VD-VI menor a uno. Leve derrame pericárdico. Grandes vasos mediastínicos sin alteraciones. Pequeñas calcificaciones parietales del arco aórtico y la aorta ascendente. Árbol traqueo-bronquial principal permeable, con tubo endotraqueal, con su extremo distal ubicado a 34 mm de la carina. Pulmones parcialmente insuflados. Moderado derrame pleural bilateral, de mayor cuantía a derecha, asociados a condensaciones de aspecto atelectásico bilaterales. Imagen nodular heterogénea periférica en el segmento apical del LSD, que mide 6 mm. No se observan linfonodos mediastínicos aumentados de tamaño. Esqueleto torácico sin lesiones. Incidentalmente se observa la glándula tiroides levemente aumentada de tamaño y con relace heterogéneo.

Impresión:
Hallazgos sugerentes de tromboembolismo pulmonar segmentario , según lo descrito. Cardiomegalia. Leve derrame pericárdico. Pequeñas calcificaciones parietales del arco aórtico y la aorta ascendente. Derrame pleural bilateral asociado a condensaciones de aspecto atelectásico bibasales, de mayor magnitud en relación a examen del 18-06-2014. Nódulo sólido apical derecho, de naturaleza indeterminada. No visible en TC del 18-06-2014. Bocio tiroideo con realce heterogéneo, se sugiere evaluar con ecografía.